Hallazgos:
Árbol traqueo-bronquial principal permeable. Pulmones adecuadamente insuflados. Pequeños focos de condensación bilaterales, de distribución periférica, peribroncovascular y perilobulillar de predominio en lóbulos inferiores, asociadas a algunas opacidades centrilobulillares y bronquielectasias. Nódulo sólido de 7 mm en el lóbulo medio (imagen 94). Superficies pleurales y pericárdica sin alteraciones. Corazón de tamaño normal. Grandes vasos mediastínicos de trayecto y calibre normales. Ateromatosis cálcica de la aorta y troncos supraaórticos. Adenopatías paratraqueales derechas e izquierdas de hasta 13 mm y subaórtica de 6 mm.

Impresión:
Enfermedad pulmonar multifocal. Por sus características, considerar la posibilidad de neumonia organizada (ex BOOP). Nódulo pulmonar derecho de naturaleza indeterminada. Adenopatías paratraqueales y subaórtica.